Tomografía computada de tórax
Descripción de hallazgos: En los cortes incluidos del cuello llama la atención deformidad de la cuerda vocal derecha, con un área nodular y calcificación hacia posterior. Árbol tráqueo-bronquial principal permeable. Grandes vasos mediastínicos de trayecto y calibre normal. La aorta ascendente mide 30mm., la porción descendente mide 21mm. El tronco de la arteria pulmonar mide 24mm. Pulmones bien insuflados, sin imágenes de condensación ni nódulos. No se observa derrame pleural. No se observa linfonodos mediastínicos aumentados de tamaño. Corazón de tamaño normal.
Impresión: Sin hallazgos significativos intratoracicos. Alteración morfológica de cuerda vocal derecha, se sugiere complementar con TC de cuello con maniobras de fonación.